DESCRIPCIÓN DE HALLAZGOS:
Examen técnicamente adecuado, con buena opacificación de la arteria pulmonar y sus ramas. No se observan defectos de llene en el árbol arterial pulmonar compatibles con trombos. Tronco de la arteria pulmonar de 23 mm de diámetro. Cámaras cardiacas de tamaño conservado, con relación VD/VI < 1. Grandes vasos mediastínicos de calibre normales. Placas de ateroma calcificadas en arco aórtico y coronarias. No observo adenopatías mediastínicas. Superficies pleurales y pericardio sin alteraciones. Árbol traqueo-bronquial principal permeable. No observo imágenes de condensación. Bandas atelectásicas asociadas a bronquiectasias en el LM, língula y región posterior del LII. Nódulos pulmonares sólidos bien definidos subpleurales de 4 mm y 6 mm en el LM (imagen 123) y língula (imagen 143) respetivamente. Esqueleto torácico sin lesiones traumáticas ni infiltrativas evidentes.

IMPRESIÓN DIAGNÓSTICA:
Examen sin evidencias de tromboembolismo pulmonar. Dos pequeños nódulos pulmonares, de naturaleza indeterminada. Ateromatosis aórtica y de arterias coronarias.